Hallazgos:
Tráquea y bronquios principales permeables. Cánula de traqueostomía bien posicionada. Algunas secreciones a nivel de la tráquea y bronquio fuente derecho. Persiste condensación con área hipodensa central en segmento basal posterior del lóbulo superior derecho, de menor extensión que en estudio previo, dada en su aspecto más anterior han aparecido pequeñas cavitaciones en relación a opacidades nodulares. Nódulos pulmonares bilaterales, que respecto al estudio previo son más numerosos, y algunos han aumentado de tamaño, a modo de ejemplo un nódulo en el lóbulo inferior izquierdo mide 11 mm vs 4 mm en estudio previo (imagen 195). Regresión significativa del derrame pleural derecho. Atelectasias bibasales. Corazón de tamaño normal. Defecto de llene hipodenso en aurícula derecha, compatible con trombo, no visible en estudio previo. Leve cantidad de líquido pericárdico. Aorta torácica de trayecto y calibre normal. Persisten defectos de llene centrales en arteria para el lóbulo superior derecho y segmentarias, rama interlobar y segmentario basal lateral del lóbulo inferior derecho, sin cambios significativos. han aparecido otros defectos de llene centrales compatibles con trombos segmentarios para lóbulo inferior izquierdo. El tronco de la arteria pulmonar mide 29 mm. No se observan adenopatías hiliares o mediastínicas. Proceso expansivo en la región cervical que compromete principalmente la región media e izquierda, con invasión de los planos faringotraqueales. Trombosis de venas yugulares internas. Esqueleto torácico sin lesiones óseas destructivas.

Impresión:
Foco de condensación en el lóbulo superior derecho, con características sugerente de infarto pulmonar, que presenta menor extensión que en estudio previo. Nódulos pulmonares bilaterales, de mayor tamaño y en mayor número que en estudio previo, sugerente de compromiso pulmonar neoplásico secundario a patología de base, parece menos probable naturaleza infecciosa dentro de las cuales habría que considerar infección por hongos. Regresión derrame pleural derecho. Tromboembolismo pulmonar bilateral, más extenso que en estudio previo, ha aparecido un trombo en aurícula derecha. Trombosis de venas yugulares internas, estable.